Tomografía computada de tórax

Hallazgos:
Vía aérea principal permeable. Pequeño tráqueocele posterolateral derecho. No se observa focos de condensación. Nódulo subpleural en el segmento basal lateral del lóbulo inferior izquierdo de 4 mm. Pequeño nódulo de 3 mm en el mismo segmento (imagen 100). No se observa derrame pleural. Grandes vasos mediastínicos permeables y de calibre normal. Corazón de tamaño normal. Linfonodos mediastínicos de tamaño normal. No se observa adenopatías axilares ni hiliares. Esqueleto torácico sin lesiones destructivas.

Impresión:
Pequeños nódulos pulmonares izquierdos de naturaleza indeterminada.